Hallazgos: Vía aérea principal permeable. No se observa focos de condensación ni nódulos sospechosos. Escasas opacidades reticulares bibasales de distribución periférica, asociadas a algunas bandas parenquimatosas. No se observa panalización. Mínimo enfisema centrolobulillar en lóbulos superiores. No se observa derrame pleural. Grandes vasos mediastínicos de calibre conservado, con placas de ateroma calcificadas parietales aórticas y en troncos supraaórticos. Corazón de tamaño normal. Extensas calcificaciones en arterias coronarias. Clips quirúrgicos peritraqueales derechos. Linfonodos mediastínicos de tamaño normal. Esqueleto torácico sin lesiones destructivas. Quistes hepáticos y extensos quistes renales bilaterales.
Impresión: Escasos cambios fibróticos pulmonares bibasales. Mínimo enfisema pulmonar. Ateromatosis cálcica aortocoronaria y de troncos supraaórticos.